TC DE TÓRAX
HALLAZGOS: Traquea y bronquios permeables, de calibre conservado. Opacidades lineales que corresponden a atelectasias subsegmentarias de lesiones cicatriciales. Calcificaciones pleurales izquierdas. No se observan focos de condensación o nódulos sospechosos. Retornos venosos pulmonares y sistémicos normales. Corazón de tamaño normal. Electrodo de desfibrilación con extremo en la región apical del ventrículo derecho. Grandes vasos de trayecto y calibre conservado. Ateroesclerosis aórtica y de arterias coronarias. Moderado a severo derrame pericárdico difuso, que tienen densidad en rango líquido. No se observa colapso de las cámaras ventriculares ni dilatación significativa de las venas cavas. Nódulo tiroideo izquierdo calcificado como hallazgo incidental.
IMPRESIÓN: Moderado-severo derrame pericárdico no hemático. Ateroesclerosis aórtica y coronaria. Opacidades de aspecto atelectásico- cicatricial en ambos pulmones.